Informe de TC de tórax
Hallazgos: Árbol traqueobronquial principal permeable. Nódulo calcificado de 4 mm en el segmento superior del lóbulo inferior derecho y de 2 mm en el segmento basal lateral del mismo lóbulo, presentes en examen previo. Superficies pleurales y pericardio sin alteraciones. Corazón de tamaño normal. Calcificaciones coronarias y valvular aórtica. Grandes vasos mediastínicos de calibre y trayecto normales, permeables. Ateromatosis cálcica aórtica y de vasos supra aórticos. Linfonodos mediastínicos de tamaño normal. Nódulos tiroideos sin cambios. Múltiples lesiones escleróticas en columna dorsal, escápulas, esternón y arcos costales. Fractura del arco anterior de la tercera costilla derecha.
Impresión diagnóstica: Metástasis óseas sin cambios significativos. Fractura costal derecha. Ateromatosis cálcica aorto-coronaria y de vasos supra aórticos. Nódulos tiroideos.